Descripción de hallazgos:
Arbol tráqueo bronquial principal permeable. Estructuras vasculares mediastínicas de trayecto y calibre normales. Pequeña placa calcificada en la pared del arco aórtico. No se observa linfonodos mediastínicos aumentados de tamaño. Nódulo solido de 3 mm en el lóbulo superior derecho. Finas bandas atelectásicas en segmento medial del lóbulo medio y lingular inferior. Corazón de tamaño normal.

Impresión:
Pequeño nódulo pulmonar de naturaleza indeterminada.